Tomografía computada de tórax

Hallazgos:
Árbol traqueo-bronquial principal permeable. Pulmones adecuadamente insuflados, no se observan focos de condensación. Pequeño nódulo de 2 mm en el segmento superior del lóbulo inferior derecho (imagen 204) actualmente de igual tamaño que en examen previo. No se identifica nódulo del LII descrito previamente. No se observa nódulos mayores a 4 mm. Mínimo enfisema centrolobulillar pulmonar. Pleura y pericardio sin alteraciones. Corazón de tamaño normal. No observo linfonodos mediastínicos mayores de 10 mm. Grandes vasos mediastínicos de calibre y trayecto normal. Placas de ateromas calcificadas aórticas. Catéter venoso central con reservorio en hemitórax izquierdo, con extremo distal en vena cava superior. Espondilosis dorsal. No se observan lesiones óseas traumáticas ni infiltrativas. Nódulo ovalado con densidad del tejido adiposo en relación a los músculos de la región escapular derecha de 26 mm.

Impresión:
Examen sin cambios significativos.